Descripción de hallazgos:
En el parénquima pulmonar se observan múltiples nódulos de diferentes tamaños distribuidos al azar compatible con metástasis. En el pulmón derecho se observa un nódulo de mayor tamaño, paracisural de 2.2 cm y otro adyacente al bronquio para el segmento anterior del lóbulo superior derecho de 1.8 cm. A izquierda los nódulos de mayor tamaño miden 1.4 cm, ubicado en el lóbulo superior izquierdo y otro de 1.4 cm en el segmento posterior del lóbulo inferior izquierdo. Leve compromiso parenquimatoso de aspecto reticular periférico, inespecífico. Grandes vasos de configuración y calibre conservado. Corazón de tamaño normal. No se observa linfonodos hiliares o mediastínicos aumentados de tamaño. Lesión mamaria derecha de 5.6 cm de diámetro concordante con una lesión neoplásica.

Impresión diagnóstica:
Neoplasia mamaria derecha. Hallazgos compatibles con metástasis pulmonares múltiples.